TC de tórax
Antecedentes clínicos hacia de Ca de colon en control. Se dispone tomografía computada del 4 de abril del 2018 para comparar. Hallazgos. Tráquea y bronquios de calibre normal, permeables. Atelectasias subsegmentarias en lóbulo inferior derecho y lóbulo medio, sin cambios. Cisura accesoria en el lóbulo superior izquierdo. No se han agregado lesiones nodulares pulmonares ni áreas condensantes. No hay evidencias de derrame pleural. Corazón de tamaño normal. Arteria pulmonar de calibre conservado. Aorta de calibre normal, con placas de ateroma calcificadas en las paredes. No se han agregado adenopatías en mediastino. Persiste discreta hernia hiatal. No se han agregado lesiones óseas.
Impresión: Examen sin evidencias de diseminación al tórax por su enfermedad. No hay variaciones respecto del control tomográfico previo.